Informe de TC de tórax

Descripción de hallazgos:
Neumonía, sospecha de complicación, deterioro de parámetros inflamatorios. No se cuenta con tomografías previas. Hallazgos. Vía aérea principal permeable. Extensos focos de condensación que comprometen todos los lóbulos pulmonares, especialmente las regiones posteriores, de distribución periférica y peribroncovascular, asociado algunas áreas de vidrio esmerilado y leve engrosamiento septal, constituyendo un patrón en "empedrado". En algunas áreas los focos son heterogéneos, sin cavitaciones. No se observa derrame pleural. Grandes vasos mediastínicos de calibre normal. Corazón de tamaño normal, no se observa derrame pericárdico. Linfonodos mediastínicos de hasta 12 mm a nivel paratraqueal inferior derecho, hiliares derechos y subcarinal de 19 mm. Sin lesiones óseas de carácter destructivo.

Impresión diagnóstica:
Hallazgos compatibles con extensa neumonía multifocal. Adenopatías mediastínicas e hiliares derechas.